Hallazgos:
Árbol traqueobronquial principal permeable. Enfisema pulmonar paraseptal apical leve, de similar cuantía. No se identifican imágenes de condensación ni nódulos. Superficies pleurales y pericardio sin alteraciones. Corazón de tamaño normal. Grandes vasos mediastínicos sin alteraciones. Dilatación de arterias bronquiales hasta 3 mm. No se observa linfonodos mediastínicos aumentados de tamaño. Estructura ósea sin lesiones destructivas. Pequeño hemangioma del cuerpo vertebral de T11. Varices en el esófago distal.

Impresión diagnóstica:
Examen sin evidencia de metástasis en el tórax de primario conocido. Leve enfisema pulmonar, sin cambios.